Informe de TC de tórax
Hallazgos: Árbol tráqueo bronquial principal permeable. Con escasas secreciones en tráquea superior y media. No se observa foco de condensación. Nódulos calcificados en los segmentos apical del lóbulo superior derecho y en el basal lateral del lóbulo inferior izquierdo (imágenes 79 y 178), sin cambios. No han aparecido nuevos nódulos. Superficies pleurales y pericardio sin alteraciones. Corazón de tamaño normal. Grandes vasos mediastínicos de calibre y trayecto normales. Ateromatosis cálcica aórtica. No se identifican linfonodos mediastínicos aumentados de tamaño. Linfonodo cervical anterior izquierdo de 5 mm. sin variación. Esqueleto torácico sin lesiones traumáticas ni destructivas.
Impresión: Examen sin evidencias de diseminación intratorácica de primario conocido.